Informe de TC de tórax
Descripción de hallazgos: Tráquea y bronquios principales permeables. No se observan nódulos pulmonares, focos de condensación ni signos de enfermedad intersticial. Grandes vasos de configuración y calibre conservado. Corazón de tamaño normal. Linfonodos hiliares y mediastínicos de tamaño normal. Catéter de quimioterapia con extremo en vena cava. No se identifican lesiones óseas.
Impresión: Examen sin hallazgos significativos.